Hallazgos: Artefacto de movimiento. Adecuado contraste de arteria pulmonar y ramas principales. No se observa defectos de llene sugerentes de trombos en ramas centrales y segmentarias. Tronco de la arteria pulmonar de calibre normal. Corazón aumentado de tamaño en forma global, con relación VD/VI menor a 1. Aorta torácica permeable y de calibre normal. No se observa linfonodos mediastínicos aumentados de tamaño. Vía aérea central principal permeable, con algunas secreciones en el lumen de la tráquea. Tubo endotraqueal con extremo aproximadamente a 3 cm de la carina. Focos de condensación parcial de los lóbulos inferiores. Leve derrame pleural derecho y moderado derrame pleural izquierdo. No se observa neumotórax. Catéter venoso yugular derecho con extremo insinuado en aurícula derecha. Sonda enteral con extremo infradiafragmático.
Impresión diagnóstica: Examen sin evidencias de tromboembolismo pulmonar. Cardiomegalia. Focos de condensación en lóbulos inferiores. Leve derrame pleural derecho y moderado a izquierda.